Hallazgos: Examen técnicamente adecuado, con buena opacificación de la arteria pulmonar y sus ramas. No se observan defectos de llene en el árbol arterial pulmonar compatibles con trombos. Tronco de la arteria pulmonar de 21 mm de diámetro. Cámaras cardiacas de tamaño conservado, con relación VD/VI < 1. Linfonodo paracardíaco aumentado de tamaño, mide 8 mm (imagen 206) Linfonodos retrocrurales levemente aumentados de tamaño, de hasta 8 mm de diámetro menor. Superficies pleurales y pericardio sin alteraciones. Árbol traqueo-bronquial principal permeable. Pulmones adecuadamente insuflados, sin imágenes de condensación. Se observan dos pequeñas opacidades subpleurales derechas, de aspecto benigno. (imágenes 128 y 160) Secuela de fractura de tercer arco costal anterior izquierdo. Esqueleto torácico sin lesiones infiltrativas evidentes. Stent biliar parcialmente visible. Leve cantidad de aire en vía biliar intrahepatica.
Impresión diagnóstica: Linfonodos paracardíaco y retrocrurales aumentados levemente de tamaño. Examen sin evidencias de tromboembolismo pulmonar.